TOMOGRAFÍA COMPUTADA DE TÓRAX

ANTECEDENTES:
Reflujo gastroesofágico, sin esofagitis.

DESCRIPCIÓN DE HALLAZGOS:
Vía aérea principal permeable. Leve engrosamiento bronquial. Pulmones adecuadamente insuflados, no se identifican condensaciones ni nódulos pulmonares mayores a 5 mm de diámetro. Trazas de enfisema centrolobulillar en lóbulo superior derecho. Superficies pleurales y pericardio sin alteraciones. Corazón de tamaño normal. Grandes vasos mediastínicos de trayecto y calibre normales. No se identifican linfonodos mediastínicos aumentados de tamaño. Esqueleto torácico sin lesiones óseas traumáticas ni destructivas.

IMPRESIÓN DIAGNÓSTICA:
Trazas de enfisema centrolobulillar.